TC DE TÓRAX
DESCRIPCIÓN DE HALLAZGOS: Árbol tráqueo-bronquial principal permeable. Defecto de llene en el segmento posterior del lóbulo inferior derecho compatible con trombo. El tronco de la arteria pulmonar mide 23 mm. La aorta ascendente mide 29 mm y la descendente 23 mm Se observan al menos 10 nódulos pulmonares, que varían entre 3 y 7 mm, el mayor de ellos en el segmento basal anterior del LID. No se observan focos de condensación. No se observa derrame pleural. Linfonodos mediastínicos de tamaño normal. Corazón de tamaño normal con relación VD/VI menor de 1.
IMPRESIÓN: Hallazgos de tromboembolismo pulmonar segmentario sin signos de sobrecarga derecha. Nódulos pulmonares bilaterales de naturaleza indeterminada.